Informe de TC de tórax

Descripción de hallazgos:
Se logra adecuado contraste a nivel de arteria pulmonar y ramas segmentarias. No se observan defectos de llene sugerentes de trombos. Arteria pulmonar a nivel de la bifurcación de calibre normal, con diámetro de 25 mm. Aorta torácica de calibre normal, con múltiples placas de ateroma calcificadas. Medidas: Plano valvular 22 mm. Plano sinusal 32 mm. Unión sinotubular 26 mm. Aorta ascendente 32 mm. Arco aórtico transverso 23 mm. Istmo 25 mm. Aorta descendente 22 mm. Aorta infradiafragmática 22 mm. Aumento de tamaño de las cámaras cardiacas izquierdas. Sin desviación de septo y con relación VD/VI menor a 1. Calcificaciones de arterias coronarias. Origen común del tronco arterial braquiocefálico derecho y arteria carótida común izquierda, los que se muestran elongados. Placa de ateroma con calcificaciones en el segmento proximal de la arteria subclavia izquierda, que produce una estenosis cercana al 50%. Árbol tráqueo-bronquial principal permeable. Engrosamiento de paredes bronquiales. Pulmones sin imágenes de condensación ni nódulos mayores de 4 mm. Engrosamiento septal bilateral, simétrico. No se observa derrame pleural. No se observa linfonodos mediastínicos aumentados de tamaño. Quistes renales bilaterales.

Impresión diagnóstica:
Examen sin evidencia actual de tromboembolismo pulmonar. Signos de edema intersticial pulmonar. Aumento del tamaño de las cavidades cardiacas izquierdas. Ateromatosis cálcica de aorta, coronarias y troncos arteriales supraaórticos,, con estenosis del 50% del segmento proximal de la arteria subclavia izquierda.